HALLAZGOS:
Examen limitado por la presencia de artefactos de movimiento. Se logra adecuado contraste a nivel de arteria pulmonar y ramas segmentarias. No se observan defectos de llene sugerentes de trombos. Arteria pulmonar a nivel de la bifurcación de calibre normal. Cámaras cardiacas aumentadas de tamaño, sin desviación de septo y con relación VD/VI menor a 1. Árbol tráqueo-bronquial principal permeable. Grandes vasos mediastínicos de trayecto y calibre normal. Atelectasias pasivas de segmentos basales posteriores de ambos lóbulo inferiores. No se observa condensación ni nódulos. Derrame pleural bilateral de leve a moderada cuantía, con algunas burbujas de gas en relación al plano pleural izquierdo, posiblemente secundario a instrumentalización, correlacionar con antecedentes. No se observa linfonodos mediastínicos aumentados de tamaño.

IMPRESIÓN DIAGNÓSTICA:
Examen sin evidencias de tromboembolismo pulmonar. Cardiomegalia en mayor medida de cavidades izquierdas. Derrame pleural bilateral de leve a moderada cuantía.